DESCRIPCIÓN DE HALLAZGOS:
Árbol traqueo-bronquial principal permeable. Cambios postquirúrgicos pulmonares apicales derechos. No se observa imágenes de condensación. Algunas bulas apicales bilaterales de hasta 14 mm y leve enfisema paraseptal, sin cambios. Pequeños nódulos pulmonares derechos y del lóbulo medio, menores de 4 mm y sin cambios. No se observa nódulos sospechosos. Superficies pleurales y pericárdica sin alteraciones. Corazón de tamaño normal. Grandes vasos mediastínicos de trayecto y calibre normales. Ateromatosis aórtica. Linfonodos mediastínicos e hiliares de tamaño normal. Esqueleto torácico sin lesiones destructivas ni infiltrativas evidentes.

IMPRESIÓN DIAGNÓSTICA:
Examen sin variaciones respecto a estudio previo.